TC de tórax

Hallazgos:
Árbol tráqueo bronquial principal permeable. Estructuras vasculares y mediastínicas de trayecto y calibre normales. No se observa linfonodos mediastínicos aumentados de tamaño. Cámaras cardiacas de tamaño normal. No se observa derrame pleural. No se observa pericárdico. Dos nodulos solidos de 3 mm en el segmento superior del lóbulo inferior izquierdo. Nódulo de 5 mm de diámetro en el segmento posterior del lóbulo superior derecho, de forma poligonal, posiblemente linfonodo intrapulmonar En ambos pulmonares se observan unos focos aislados de densidades reticulares intra lobulillares, asociadas a bronquiectasias por tracción sugerentes de fibrosis. Pequeños nódulo calcificado de aspecto benigno en el lóbulo inferior derecho.